TC de tórax

Descripción de hallazgos:
Examen técnicamente adecuado, con buena opacificación de la arteria pulmonar y sus ramas. No se observan defectos de llene en el árbol arterial pulmonar compatibles con trombos. Tronco de la arteria pulmonar de 22 mm de diámetro. Corazón de tamaño normal. La aorta ascendente, mide 40 mm de diámetro. Tortuosidad de la aorta descendente. Gruesas placas de ateroma parcialmente cálcificadas aórtica, en el origen de los vasos supraaórticos y coronarias No se observan linfonodos mediastínicos aumentados de tamaño. No se observa derrame pleural ni pericárdico. Árbol traqueo-bronquial principal permeable. Leve engrosamiento bronquial bilateral. Atelectasia subsegmentaria basal posterior derecha Tenues opacidades parenquimatosas perivertebrales derechas, de aspecto residual. Esqueleto torácico sin lesiones traumáticas ni infiltrativas.

Impresión diagnóstica:
Examen sin evidencias de tromboembolismo pulmonar. Leve dilatación de la aorta ascendente. Aterosclerosis aórtica y coronaria.